Informe de TC de tórax
Descripción de hallazgos: Árbol tráqueo-bronquial principal permeable. No observo focos de condensación. Pequeños nódulos pulmonares derechos menores a 4 mm, sin cambios con respecto al estudio previo. No se observan nuevos nódulos pulmonares. No observo derrame pleural. Corazón de tamaño normal. No observo derrame pericárdico. Grandes vasos mediastínicos de calibre y trayecto normales. Mínimas placas calcificadas aórticas. No observo linfonodos mediastínicos aumentados de tamaño. Pequeña hernia diafragmática póstero-medial izquierda, con contenido adiposo. Nódulos tiroideos bilaterales, el mayor de ellos de 18 mm el cual se extiende al mediastino superior, sin cambios significativos. Esqueleto torácico sin lesiones traumáticas ni infiltrativas evidentes.
Impresión: Pequeños nódulos pulmonares, de naturaleza indeterminada, estables. Nódulos tiroideos, sin cambios significativos. Resto del estudio sin cambios.